Tomografía computada de tórax

Hallazgos:
Arbol tráqueo bronquial principal permeable. Pulmones insuflados, con pequeña atelectasia subsegmentaria en el segmento anterior del lóbulo superior derecho. No se observan imágenes de condensación. Pequeño nódulo subpleural de 3 mm. en el segmento basal anterior derecho (imagen 88). Superficies pleurales y pericardio sin alteraciones. Corazón de tamaño normal. Grandes vasos mediastínicos de calibre y trayecto normales. Arteria pulmonar de calibre normal, permeable en sus ramas principales. No se observa linfonodos mediastínicos aumentados de tamaño. Esqueleto torácico sin alteraciones.

Impresión diagnóstica:
Pequeño nódulo pulmonar derecho sugerente de linfonodo.